TOMOGRAFÍA COMPUTADA DE TÓRAX

DESCRIPCIÓN DE HALLAZGOS:
Reservorio de quimioterapia en región pectoral derecha con su extremo distal en aurícula derecha. Marcapasos en región pectoral izquierda con sus electrodos en aurícula y ventrículo derecho Árbol traqueo-bronquial principal permeable. Sin imágenes de condensación. Nódulos calcificados de aspecto residual en ambos campos. No se demostró nódulos sospechosos. Bandas atelectásicas subsegmentarias bibasales En lóbulo medio de observa bronquieclectasia por tracción asociada a leve retículo, algunos opacidades en árbol en brote agrupadas en ambos lóbulos inferiores. Superficies pleurales y pericardio sin alteraciones. Corazón de tamaño normal Aorta ascendente de hasta 41 mm con trayecto normal. Calcificaciones parietales en ramas supra-aórticas, arco aórtico y segmento descendente. Tronco de la arteria pulmonar de 28 mm y de trayecto normal. Cambios en mediastino por cirugía de revascularización miocárdica. Estenosis significativa de la vena cava superior, craneal a la desembocadura de la ácigos, con abundante flujo colateral venoso paravertebral y mediastínico con drenaje a través de la ácigos a la cava superior distal. Esqueleto torácico con cambios degenerativos. Sin lesiones traumáticas ni infiltrativas evidentes.

IMPRESIÓN DIAGNÓSTICA:
Sin evidencia de diseminación de primario conocido. Focos de bronquiolitis en lóbulos inferiores. Estenosis de la vena cava superior, flujo venoso colateral abundante. Dilatación leve de la aorta ascendente.